HALLAZGOS:
Adenopatías cervicales bajas, la mayor en compartimiento IV-VI derecho que mide 42 mm de diámetro y produce colapso de la vena yugular ipsilateral. En un plano posterior al cartílago cricoides se observa engrosamiento de partes blandas que se extiende hacia caudal improntando y probablemente invadiendo la pared posterior de la traquea. También contacta con el esófago, sin apreciarse un claro plano de clivaje con éste. Saliente de perfil del lumen de esófago proximal. Árbol tráqueo-bronquial principal permeable. Grandes vasos mediastínicos de trayecto y calibre normal. Pulmones bien insuflados, sin sombras de condensación, con pequeñas bandas fibrosas en lóbulo superior izquierdo, el cual se observa disminuido de volumen. Múltiples nódulos pulmonares bilaterales diseminados, el mayor de ellos de 11mm en lóbulo inferior izquierdo. No se observa derrame pleural. Linfonodo pretraqueales de hasta 13mm, retrotraqueales de hasta 15 mm e hiliar derecho de 8mm. Corazón de tamaño normal. Calcificaciones parietales en aorta toráxica.

IMPRESIÓN DIAGNÓSTICA:
Nódulos pulmonares bilaterales compatibles con metástasis Adenopatías cervicales y mediastínicas. Engrosamiento pared posterior de la laringe con probable invasión de la tráquea. Saliente de perfil de la pared esofágica que podría corresponder a divertículo esofágico o lesión secundaria a invasión local.